Informe de TC de tórax
Hallazgos: Árbol traqueobronquial principal permeable. Persiste engrosamiento bronquial, con mayor compromiso de los segmentos basales, lóbulo medio y língula. Las opacidades nodulares de los segmentos apical (imagen 86), segmento superior del lóbulo inferior derecho (imagen 157) y segmento basal posterior derecho (imagen 195), presentan tendencia a la consolidación, sin cambios significativos de tamaño. Nódulo cavitado en el segmento posterior del lóbulo superior derecho (imagen 128), sin cambios significativos. Algunas de las lesiones de cavitadas visibles en estudio previo, de estas últimas en particular las localizadas en lóbulo medio (imagen 173), língula (imagen 164, imagen 138) y en bases pulmonares (imagen 176), muestran tendencia al engrosamiento de su pared , leve disminución de tamaño y consolidación. Leve mayor consolidación de los focos de condensación en lóbulo medio con disminución de tamaño de las cavitaciones. Persistencia del engrosamiento pleural no focal, sin cambios significativos. No se observa derrame pleural. Corazón y grandes vasos mediastínicos, de características normales. No se identifican adenopatías mediastínicas. Resto del examen sin cambios.
Impresión: Control de enfermedad pulmonar difusa, con extensas cavitaciones pulmonares bilaterales que al comparar con estudio previo muestran tendencia a disminuir de tamaño y consolidar. La mayoría de los nódulos pulmonares cavitados descritos previamente, también muestran tendencia a consolidar y a disminuir su tamaño.